DESCRIPCIÓN DE HALLAZGOS:
Naso, hipo y orofaringe de morfología conservada. Glándulas submandibulares y parótidas de aspecto tomográfico conservado. Arterias carótidas y venas yugulares permeables. Linfonodos aumentados de tamaño a nivel del espacio cervical IV a izquierda, midiendo hasta 18 mm de diámetro. Glándula tiroides y vértices pulmonares sin alteraciones. A nivel del opérculo toráxico parasagital izquierdo, espacios cervicales VI-VII, se identifica una colección liquida, bien delimitada, con marcado realce tras la administración de medio de contraste que mide 22 mm de diámetro mayor asociada a aumento de la atenuación del tejido adiposo adyacente y del espacio cervical superficial además de aumento de volumen de aspecto edematoso del músculo esternocleidomastoideo izquierdo, que provoca leve desplazamiento de la traquea a derecha y que se extiende hacia el aspecto superior del mediastino. Traquea y bronquios principales permeables. En el segmento superior del lóbulo inferior izquierdo se observa reticulado inter y intralobulillar de aspecto inespecífico asociado a bandas atelectásicas subsegmentarias bibasales. No se observa derrame pleural. Linfonodos mediastínicos menores a 10 mm de diámetro. Corazón de tamaño normal. No se identifica derrame pericárdico. Aorta y ramas principales de calibre conservado.

IMPRESIÓN DIAGNÓSTICA:
Colección liquida de aspecto inflamatorio a nivel del opérculo toráxico que contacta el aspecto anterior y superior del mediastino asociada a adenopatías cervicales izquierdas. Se sugiere controlar evolucion posterior a la resolución del cuadro agudo con el objeto de descartar enfermedad subyacente.